TC de tórax
Hallazgos: Árbol tráqueo-bronquial principal permeable. Pulmones adecuadamente inspirados, con pequeñas bandas atelectásicas en el segmento anterior del lóbulo superior derecho y en el lóbulo medio y língula. No se observan nódulos pulmonares. Leve enfisema paraseptal hacia ambos vértices pulmonares. Bula de 14 mm en lóbulo inferior derecho. No se observa derrame pleural. Grandes vasos mediastínicos de trayecto y calibre normal. No se observa linfonodos mediastínicos aumentados de tamaño. Corazón de tamaño normal.
Impresión: Leve enfisema paraseptal. Quiste enfisematoso en el lóbulo inferior derecho. Bandas atelectásicas subsegmentarias bilaterales.